Descripción de hallazgos: Vía aérea principal permeable, algunas secreciones en el lumen de la tráquea. Derrame pleural bilateral leve, de menor cuantía. Placa pleural calcificada anterior en el lóbulo superior izquierdo. No han aparecido focos de condensación. Corazón y vasos del mediastino sin cambios. No han aparecido adenopatías. Resto del estudio sin cambios significativos.